HALLAZGOS:
Árbol traqueo-bronquial principal permeable. Pulmones sin imágenes de condensación ni nódulos sospechosos. Pequeños nódulos sólidos poligonales subpleurales menores de 5 mm, en el segmento basal lateral del lóbulo inferior izquierdo (imagen 218 y 253), en el segmento lateral del lóbulo medio (imagen 217) y adyacente la cisura menor derecha (imagen 173), sin cambios. Atelectásicas subsegmentarias bibasales. Derrame pleural bilateral de mayor cuantía, moderado, mayor a derecha, con densidad de agua y sin signos de organización. Moderado derrame pericárdico de similar cuantía, bolsillo mayor de 20 mm. Dilatación del ventrículo y aurícula derechos. Tronco de la arteria pulmonar dilatado, mide 31 mm de diámetro. Aorta torácica y vasos supraaórticos de calibre y trayecto conservados, permeables. No se identifican adenopatías mediastínicas ni hiliares. Adenopatías axilares, retropectorales y supraclaviculares bilaterales de hasta 16 mm. Esqueleto torácico sin lesiones infiltrativas ni traumáticas. Edema del tejido adiposo subcutáneo de la pared torácica y del mediastino.

IMPRESIÓN DIAGNÓSTICA:
Derrame pleural moderado bilateral, mayor a derecha, de mayor cuantía que en examen previo. Moderado derrame pericárdico, de similar cuantía. Signos de hipertensión pulmonar. Pequeñas adenopatías axilares y supraclaviculares bilaterales.